Tomografía computada de tórax

Hallazgos:
Artefacto de movimiento respiratorio. Árbol traqueobronquial principal permeable. No se identifican focos de condensación ni nódulos pulmonares mayores de 5 mm. Atelectasias subsegmentarias bibasales. No se observa derrame pleural. Corazón aumentado de tamaño, con leve derrame pericárdico. Aneurisma de la aorta ascendente, mide hasta 51 mm, con leve mayor magnitud en estudio previo. Aorta torácica descendente elongada y tortuosa, presenta severa dilatación de hasta 53 mm de diámetro máximo, con extensas placas de ateroma mixtas. También se identifican placas de ateroma calcificadas en la vasos supraaórticos y arterias coronarias. Algunas adenopatías mediastínicas paratraqueales y subcarinales de hasta 14 mm en su eje corto. Esqueleto torácico sin evidencia de lesión ósea agresiva. Marcapasos en región pectoral izquierda con electrodos en aurícula y ventrículo derechos. Granuloma esplénico calcificado de aproximadamente 12 mm, sin cambios. Lesiones de aspecto quístico renales izquierdas de hasta 19 mm.

Impresión:
Aneurismas de la aorta ascendente y descendente. Ateromatosis aórtica, de vasos supraaórticos y arterias coronarias. Cardiomegalia asociada a leve derrame pericárdico. Adenopatías mediastínicas inespecíficas.